TC de tórax

Hallazgos:
Árbol traqueo bronquial principal permeable. Impactación mucosa de la vía aérea distal, especialmente en lóbulos superiores. Pulmones sin focos de condensación. Se han resuelto los nódulos pulmonares en vidrio esmerilado descritos en los estudios previos. No han aparecido nódulos mayores de 5 mm. Leve enfisema centroacinar y paraseptal. Banda atelectásica cicatricial en el segmento medial del lóbulo medio. Superficie pleural y pericardica sin lesiones. Corazón de tamaño normal. Grandes vasos mediastínicos de calibre conservado. Ateromatosis de arterias coronarias, aorta y vasos supraaórticos. Stent en DA. No se observa linfonodos mediastínicos mayores de 10 mm. No se observa lesiones traumaticas ni infiltrativas en esqueleto torácico. Espondilosis dorsal. Reservorio de quimioterapia en región pectoral derecha, con extremo distal de catéter en unión cavoatrial. Pequeño nódulo hipodenso tiroideo izquierdo.

Impresión:
Resolución de los pequeños nódulos en vidrio esmerilado bilaterales. Enfisema pulmonar leve. Ateromatosis aortocoronaria y de vasos supraaórticos. Pequeño nódulo tiroideo izquierdo.